Tomografía computada de tórax

Hallazgos:
Árbol tráqueo-bronquial principal permeable. Grandes vasos mediastínicos de trayecto y calibre normal. Como variante anatomica se observa nacimiento de arteria carotida izquierdadesde tronco braqiocefalico derecho Pequeños nódulos en lóbulo medio subcisural de 4 mm (imagen 84) y en segmento anterior de lóbulo superior derecho de 3 mm (imagen 62) sin cambios con respecto a examen del 04.01.2013. No se observa derrame pleural. No se observa linfonodos mediastínicos aumentados de tamaño. Corazón de tamaño normal.

Impresión diagnóstica:
Pequeños nodulos pulmonares de naturaleza indeterminada, sin cambios.